Tomografía computada de tórax

Hallazgos:
Árbol traqueo bronquial principal permeable. Opacidades reticulares subpleurales posteriores en ambas bases asociado a foco de ocupación del espacio aéreo que no se modifican con el paciente en prono. Pequeños engrosamientos pleurales posteriores bilaterales de hasta 3 mm, en el tercio medio del tórax. Pericardio sin alteraciones. Corazón con aumento de tamaño en el VI y calcificaciones en el septo. Grandes vasos mediastínicos de calibre y trayecto conservado. Stent en la arteria descendente anterior. No se observan linfonodos mediastínicos mayores a 10 mm. Nódulo tiroideo derecho de 28 mm. Pequeño foco esclerótico en el séptimo arco costal posterior izquierdo, compatible con foco de enostosis.

Impresión:
Opacidades reticulares basales con pequeños focos de relleno alveolar inespecíficos. Pequeñas placas pleurales que podrían estar en contexto de enfermedad pleural relacionada al asbesto. Cardiomegalia. Secuela isquémica en el VI. Nódulo tiroideo derecho.